INFORME DE TC DE TÓRAX
HALLAZGOS: Tráquea y bronquios principales permeables. Bronquios de pared engrosada con bronquiectasias cilíndricas y varicosas bilaterales de predominio en lóbulos inferiores. Opacidades en vidrio esmerilado y de relleno alveolar en el lóbulo inferior derecho. Múltiples nódulos espiculados bilaterales algunos con calcificaciones los de mayor tamaño en el lóbulo superior izquierdo de 8mm (imagen 96), 5mm (imagen 108), en el lóbulo medio de 6mm (imagen 149) y en el lóbulo inferior derecho de 11mm (imagen 231), este último rodeado de vidrio esmerilado. Enfisema centrolobulillar. Placas pleurales calcificadas bilaterales con atelectasia redonda basal derecha. Derrame pleural derecho loculado. No se observa derrame pericárdico. Corazón de tamaño normal. Grandes vasos mediastínicos de calibre normal con placas calcificadas aórticas. Adenopatía paratraqueal inferior derecha de 14mm. Esqueleto torácico sin lesiones traumáticas ni infiltrativas evidentes.
IMPRESIÓN: Bronquiectasias bilaterales ocn engrosamiento de la pared de predominio de ambos lóbulos inferiores, de aspecto inflamatorio-infeccioso. Opacidades en vidrio esmerilado y de relleno alveolar en el lóbulo inferior derecho de aspecto inflamatorio-infeccioso. Múltiples pequeños nódulos bilaterales de aspecto sospechoso que se sugieren controlar Enfisema centrolobulillar. Calcificaciones pleurales bilaterales con atelectasia redonda basal derecha sugerentes de enfermedad pleural asociada a exposición a asbesto. Derrame pleural derecho loculado. Ateromatosis aórtica. Adenopatía mediastínica.